DESCRIPCIÓN DE HALLAZGOS: Árbol tráqueo bronquial permeable. Engrosamiento parietal bronquial difuso. Fenómenos de impactación mucosa de la vía aérea periférica en el lóbulo inferior izquierdo. Moderado enfisema centrolobulillar y paraseptal bilateral. Pequeñas opacidades de relleno alveolar y vidrio esmerilado peribroncovasculares en el lóbulo superior derecho, segmento basal anterior del lóbulo inferior derecho y en la língula. Nódulos calcificados de 10 mm en el segmento apical del lóbulo superior derecho y de 5 mm en el segmento apical del lóbulo inferior izquierdo, benignos. No se observa nódulos pulmonares sospechosos. Superficies pleurales lisas. No se observa derrame pleural. Corazón de tamaño normal. Calcificaciones coronarias. Grandes vasos del mediastino de calibre normal, permeables. Ateromatosis aórtica cálcica. No se observa adenopatías mediastínicas ni hiliares. Algunos linfonodos se encuentran calcificados. Esqueleto torácico sin alteraciones significativas.
IMPRESIÓN: Algunos focos relleno alveolar y vidrio esmerilado peribronquiales bilaterales, probablemente en contexto inflamatorio-infeccioso. Moderado enfisema pulmonar. Ateromatosis aorto-coronaria.